TC de tórax
Descripción de hallazgos: Árbol traqueo-bronquial principal permeable, con impactaciones mucosas. Ascenso de la cúpula frénica izquierda. Bronquiectasias y bronquiolectasias por tracción en todos los lóbulos pulmonares, asociadas a tenue vidrio esmerilado y engrosamiento de la pared bronquial, el compromiso tiene distribución peribroncovascular, homogéneo y sin gradiente craneocaudal, cambios que presentan progresión, lo que es más notorio en los lóbulos inferiores y la língula. Quistes aéreos de pared fina de hasta 16 mm en el lóbulo inferior izquierdo y pequeños focos de panalización en el lóbulo inferior izquierdo. sin cambios. Superficies pleurales y pericardio sin alteraciones. Corazón de tamaño normal. Aumento de diámetro del tronco de la arteria pulmonar, mide 31 mm. El resto de los vasos mediastínicos de calibre y trayecto conservados. Calcificaciones parietales del arco aórtico. No se observa adenopatías. Espondilosis dorsal en columna torácica. No se observa lesiones infiltrativas evidente en esqueleto torácico. Pequeño nódulo suprarrenal izquierdo de 14 mm, con caracteres de adenoma.
Impresión diagnóstica: Hallazgos compatibles con neumonitis por hipersensibilidad crónica, con signos de progresión de la fibrosis. Aumento del diámetro del tronco de la arteria pulmonar. Ateromatosis aórtica.